Informe de TC de tórax
Hallazgos: Lobectomía inferior derecha, con clips quirúrgicos y sutura en el muñón bronquial. El espacio pleural residual se encuentra ocupado por líquido y aire con un tubo de drenaje que ingresa en el cuarto espacio intercostal derecho. En la cavidad pleural adyacente al tubo pleural se observa una estructura ovoidea que alberga burbujas de gas en su interior ¿material hemostático? La tráquea y el resto de las ramas bronquiales principales se encuentran permeables y de calibres normales. No se identifican nódulos pulmonares. Corazón de tamaño normal. No se ve derrame pericardico. Aorta torácica, arteria pulmonar y troncos supraaórticos de calibres conservados. Linfonodo subclavio derecho de 10 mm en su diámetro menor. Múltiples linfonodos en espacio prevascular con una imagen nodular de 1,4 cm de diámetro mayor. Linfonodo para traqueal de 8 mm en su eje menor. En cortes abdominales bajos se identifican signos de hepatectomía parcial derecha, cambios post quirúrgicos en pared abdominal, esplenomegalia y hernia de pared abdominal supraumbilical derecha con asas de intestino.
Impresión: Lobectomía inferior derecha con pequeño derrame pleural loculado basal posterior.